TC DE TÓRAX
HALLAZGOS: Árbol traqueo-bronquial principal permeable. Pulmones adecuadamente insuflados, sin imágenes de condensación ni nódulos. Pequeñas bronquiectasias por tracción y retículo periosteofitario, sin relevancia. Superficies pleurales y pericardio sin alteraciones. Corazón aumentado de tamaño normal. Grandes vasos mediastínicos de trayecto y diametro normales. La aorta ascendente mide 33 mm de diámetro y el tronco de la arteria pulmonar 29 mm. Cable de marcapaso con sonda cuyo extremo se localiza en ventrículo derecho. No se observa linfonodos mediastínicos aumentados de tamaño en este estudio.
IMPRESIÓN: Cardiomegalia.